TC de tórax

Descripción de hallazgos:
Árbol traqueo-bronquial principal permeable. No se observan imágenes de condensación. Opacidad nodulares cisurales, alguna de morfología triangular de hasta 8 mm, con respecto a linfonodos intrapulmonares (imágenes 148, 138, 126, 122). Nódulo subpleural basal posterior derecho de 6mm y otros dos pequeños nódulos menores de 3 mm en lóbulo superior derecho (imagen 111) y en língula (imagen 140), sin cambios. Superficies pleurales y pericardio sin alteraciones. Corazón de tamaño normal. Grandes vasos mediastínicos de trayecto y calibre normales. Reservorio de quimioterapia en región pectoral derecha con extremo distal del catéter en vena cava superior. No se observan linfonodos mediastínicos aumentados de tamaño. Esqueleto torácico sin lesiones agresivas.

Impresión diagnóstica:
Pequeño nódulo subpleural basal derecho, sin cambios. No han aparecido nuevos nódulos pulmonares.